Informe de TC de tórax
Hallazgos: Vía aérea principal permeable. No se observa focos de condensación ni nódulos pulmonares sospechosos. Leve enfisema paraseptal y centrolobulillar bilateral. No se observa derrame pleural. Grandes vasos mediastínicos de calibre y trayecto normales. Algunas placas de ateroma parcialmente calcificadas en la aorta descendente. No se observa placas de ateroma calcificadas en la raíz aórtica ni en la aorta ascendente. Corazón levemente aumentado de tamaño. Extensas calcificaciones en arterias coronarias. No se observa derrame pericárdico. Linfonodos mediastínicos de tamaño normal. Esqueleto torácico sin lesiones infiltrativas.
Impresión: Ateromatosis de arterias coronarias. Leve enfisema pulmonar.